INFORME DE TC DE TÓRAX

HALLAZGOS:
Tráquea y bronquios fuentes permeables. Grandes vasos mediastínicos de calibre y trayecto conservado. Pulmones bien insuflados. Los nódulos pulmonares no han presentado cambios respecto a estudio previo. En la tomografía actual se evidencian dos pequeños nódulos en relación a rama anterior del bronquio del lóbulo superior derecho sugerente de impactación mucosa a este nivel. No han aparecido nuevos nódulos. Superficies pleurales sin alteraciones. Corazón de tamaño conservado. No se observa derrame pericárdico. Pericardio sin alteraciones. No se observan linfonodos mediastínicos aumentados de tamaño. No se observan lesiones en ventana ósea. Tiroides ausente.

IMPRESIÓN:
Nódulos pulmonares de carácter indeterminado, sin variaciones respecto a estudio previo.